TOMOGRAFÍA COMPUTADA DE TÓRAX
DESCRIPCIÓN DE HALLAZGOS: Árbol traqueo-bronquial principal permeable. Pulmones adecuadamente insuflados, sin imágenes de condensación. La opacidad en vidrio esmerilado en segmento posterior del lóbulo superior derecho (imagen 76) y opacidad alargada paracisural en segmento superior del lóbulo inferior derecho (imagen 92), sin cambios respecto a estudios previos. Superficies pleurales y pericardio sin alteraciones. Corazón de tamaño normal. Grandes vasos mediastínicos de trayecto y calibre normales. No se observan linfonodos mediastínicos mayores de 10 mm de diámetro menor. Lóbulo tiroideo derecho aumentado de tamaño con extensión hacia posterior, sin cambios. Reservorio de quimioterapia en pared torácica derecha, con extremo distal en vena cava superior. Esqueleto torácico sin lesiones traumáticas ni infiltrativas evidentes. Alteraciones degenerativos de la columna dorsal, sin cambios.
IMPRESIÓN DIAGNÓSTICA: Examen sin hallazgos sugerentes diseminación endotorácica y sin cambios significativos con respecto a estudios previos.